Informe de TC de tórax
Hallazgos: Árbol traqueo bronquial principal permeable. Silueta cardiaca de tamaño normal. No se identifica derrame pericárdico. No observo adenopatías mediastínicas. Aorta y tronco supraaórticos principales de calibre normal y permeables. Arteria pulmonar en límite superior de normalidad. Mide 31 mm. En el parénquima pulmonar no observo focos de condensación. Se observan tres pequeños nódulos , mal delimitados en el segmento basal posterior derecho menores de 5 mm de diámetro. No observo signos de neumotórax. Múltiples imágenes de sustitución blásticas costales, esternales y algunas vértebras en marfil a nivel de la columna dorso lumbar, con compromiso de elementos posteriores sin cambios significativos.
Impresión: Nódulos pulmonares con densidad en vidrio esmerilado en el lóbulo inferior derecho. Múltiples lesiones osteoblasticas de aspecto secundario. Nodulos pulmonares de reciente aparición compatible con metástasis. /addendum 17-Oct-12 Addendum creado por [NOMBRE] Addendum: INFORME PACIENTE PROTOCOLO SEGÚN RECIST LESIONES TARGET: No hay LESIONES NO TARGET Nº Órgano Subsitio 1 Pulmon derecho Segmento basal posterior LID Presente X Ausente Ä 2 Columna dorsal Lesiones vertebrales blasticas Presente X Ausente Ä LESIONES NUEVAS : No Hay